Informe de TC de tórax

Hallazgos:
El tronco y las ramas de la arteria pulmonar se representan con una adecuada opacificación. No se observan defectos de llenado sugerentes de trombos en las arterias pulmonares hasta sus ramas segmentarias. Tronco de la arteria pulmonar de diámetro normal (2,3 cms) Corazón de tamaño normal, con relación ventrículo derecho/ventrículo izquierdo menor a 1. No se observa derrame pericárdico. Calcificaciones de arterias coronarias. Aorta torácica de calibre conservado con calcificaciones parietales. Árbol traqueobronquial principal permeable. A nivel del parénquima pulmonar no se observan focos de condensación. Nodulo pulmonar de 2 mm en segmento apicoposterior del lóbulo superior izquierdo. Derrame pleural bilateral de leve cuantía, con atelectasia pasiva de segmentos basales bilaterales. No se observan linfonodos mediastínicos mayores de 10 mm. Nódulo hipodenso en el lóbulo tiroideo derecho. Cambios degenerativos de la columna dorsal con densos focos de enostosis en algunos cuerpos vertebrales dorsales inferiores.

Impresión:
Examen negativo para Tromboembolismo pulmonar. Derrame pleural leve con atelectasia pasiva de segmentos basales de lóbulos inferiores. Nódulo pulmonar izquierdo de naturaleza indeterminada. Nódulo tiroideo derecho que se sugiere caracterizar con ecografía. Espondilosis dorsal.